Hallazgos:
Examen técnicamente adecuado, con buena opacificación de la arteria pulmonar y sus ramas. No se observa defectos de llene sugerentes de trombos. Tronco de la arteria pulmonar mide 23 mm. Cámaras cardíacas de tamaño conservado, con relación VD/VI < a 1. Calcificaciones coronarias. No se observa derrame pericárdico. Grandes vasos mediastínicos de calibre normal. Placas de ateroma mixtas en aorta y origen de subclavia izquierda. No se observa adenopatías mediastínicas. Superficies pleurales sin alteraciones. Vía aérea central permeable. Opacidades parcheadas en vidrio esmerilado periféricas que comprometen todos los lóbulos pulmonares, asociadas a focos de condensación de distribución subpleural en banda en lóbulos inferiores, de mayor extensión a derecha, algunos con morfología en atolón. No se observa lesiones óseas destructivas.

Impresión:
Sin evidencia de tromboembolismo pulmonar. Hallazgos pulmonares altamente sugerentes de neumonía por COVID-19. Ateromatosis aortocoronaria y de troncos supraaórticos.